Informe de TC de tórax

Hallazgos:
Examen técnicamente adecuado, con opacificación apropiada de la arteria pulmonar y sus ramas. No se observa defectos de llenado en la circulación arterial pulmonar compatibles con trombos. Tronco de la arteria pulmonar de 24 mm de diámetro. Cámaras cardiacas de tamaño conservado, con relación VD/VI < 1. Aorta y vena cava superior de calibre normal. Ateromatosis aórtica. Árbol traqueo-bronquial principal permeable. Se observa regresión de prácticamente todos los focos de condensación, actualmente se identifica múltiples opacidades en vidrio esmerilado en todos los lóbulos pulmonares, con distribución periférica y peribroncovascular y solo pequeños focos de condensación periféricos en el lóbulo inferior derecho. Leve aumento de leve extensión del vidrio esmerilado en los lóbulos superiores. Superficies pleurales y pericardio sin alteraciones. No ha aparecido derrame pleural. No se observa linfonodos mediastínicos aumentados de tamaño. Catéter central periférico derecho con extremo distal en vena cava superior. Muy pequeña hernia hiatal por deslizamiento. Ha aparecido un área nodular densa con aumento de densidad del plano adiposo subcutáneo de la región pectoral superior izquierda, de aproximadamente 37 mm en su extensión mayor. Resto del estudio no ofrece nuevos hallazgos relevantes a consignar.

Impresión:
Examen sin evidencias de tromboembolismo pulmonar. Regresión casi completa de los focos de condensación bilaterales a vidrio esmerilado. Área nodular y de aumento de densidad del tejido adiposo subcutáneo pectoral izquierda, pudiera corresponder a un hematoma. Resto del estudio sin cambios.